TC de tórax
Hallazgos: Adecuado contraste de la arteria pulmonar y sus ramas. No se observa defectos de llene sugerentes de trombos. Dilatación del tronco de la arteria pulmonar, ya descrito. Vena cava superior izquierda persistente. Corazón con aumento de grosor de las paredes del VI. No se observa adenopatías mediastínicas ni derrame pleural. Vía aérea principal permeable. Persisten opacidades en vidrio esmerilado peribroncovasculares bilaterales asociadas a leve dilatación bronquiolar, sin cambios significativos. Leve disminución de tamaño y densidad de una opacidad nodular del segmento apical del lóbulo superior derecho. No han aparecido focos de condensación. Esqueleto torácico sin cambios.
Impresión: Sin evidencias de tromboembolismo pulmonar. Resto sin cambios.